TC de tórax
Descripción de hallazgos: Vía aérea principal permeable. No se observa foco de condensación ni nódulos pulmonares sospechosos. Pequeña opacidad pulmonar subpleural de 4 mm. en el lóbulo superior derecho, sin cambios. No se observa derrame pleural. Grandes vasos mediastínicos de calibre normal. Corazón de tamaño normal. Linfonodos mediastínicos de tamaño normal.
Impresión: Examen sin evidencias de diseminación macroscópica intratorácica.